Hallazgos: Árbol traqueobronquial principal permeable. Persisten los signos de una enfermedad intersticial, con elementos de fibrosis que no presentan cambios significativos. Patrón en mosaico sin cambios. Algunos nódulos centrolobulillares periféricos en las regiones superiores. Se ha resuelto el foco de condensación-atelectasia de los segmentos basal, posterior y lateral del lóbulo inferior derecho. Leve engrosamiento pleural derecho. Material quirúrgico en la periferia del pulmón derecho. No se observa derrame pericárdico. Grandes vasos mediastínicos de trayecto y calibre conservados, con algunas placas de ateroma calcificadas en la pared aórtica. Corazón de tamaño conservado. Dispositivo marcapasos en tejido subcutáneo del hemitórax superior izquierdo con electrodos en aurícula y ventrículo derechos. Linfonodos mediastínicos de tamaño conservado. Fracturas antiguas de arcos anteriores de 2°, 3° y 4° costillas derechas. Persiste el aumento de tamaño de la glándula tiroides.
Impresión: Enfermedad pulmonar difusa con fibrosis, sin cambios significativos con respecto a estudio previo. Leve ateromatosis cálcica aórtica.